TOMOGRAFÍA COMPUTADA DE TÓRAX
HALLAZGOS: Árbol traqueo-bronquial principal permeable. Atelectasia y condensación en segmentos basales del LID, con broncograma aéreo. Atelectasias subsegmentarias en el lóbulo medio. Leve derrame pleural derecho, sin su engrosamiento pleural destacado. Pequeños nódulos pulmonares de 3 mm (imagen 87) y 4 mm (imagen 97) de diámetro en el LII y nódulo calcificado de 2 mm de diámetro en el LSI. Corazón de tamaño normal. Pericardio sin alteraciones. Grandes vasos mediastínicos de trayecto y calibre normales. No se observan linfonodos mediastínicos aumentados de tamaño. Esqueleto torácico sin lesiones traumáticas ni infiltrativas evidentes. Leves cambios degenerativos dorsales.
IMPRESIÓN: Atelectasia y condensación en el lóbulo inferior derecho. Leve derrame pleural derecho Pequeños nódulos pulmonares de naturaleza indeterminada.